Tomografía computada de tórax
Hallazgos: Incontables nódulos y masas pulmonares bien delimitados en todos los segmentos pulmonares, de distribución aleatoria y de centro hipodenso, confluentes en el hilio derecho y en los segmentos apical y posterior del lóbulo superior derecho, constituyendo una masa de 64 mm en su eje mayor. Árbol traqueo-bronquial principal permeable, la masa antes descrita determina leve disminución de calibre de los bronquios principales adyacentes y amputa bronquios segmentarios. Bronquiectasias aisladas en la língula. No se observa imágenes de condensación. Superficies pleural y pericárdica sin alteraciones. Grandes vasos mediastínicos de calibre trayecto normales. Placas de ateroma parcialmente calcificadas parietales aórticas. Corazón de tamaño normal. Calcificaciones en arterias coronarias en el anillo mitral. Adenopatías cervicales inferiores, retrotraqueales, paratraqueales superiores derechas e inferiores bilaterales, subaórtica, supraclaviculares izquierdas y axilares y retropectorales izquierdas, casi todas de centro hipodenso, la de mayor tamaño axilar izquierda de 27 mm, las cervicales inferiores determinan compresión de las venas yugulares internas, que se encuentran permeables. Lesión de partes blandas de realce heterogéneo osteolítica escapular izquierda de aproximadamente 31 mm.
Impresión: Múltiples nódulos y masas pulmonares bilaterales, adenopatías multicompartimentales y lesión osteolítica escapular izquierda compatibles con implantes secundarios. Ateromatosis aortocoronaria.